Informe de TC de tórax
Descripción de hallazgos: Tráquea y bronquios permeables. Leve engrosamiento bronquial bilateral. No se observan focos de condensación ni nódulos sospechosos. Bandas atelectásicas subsegmentarias basales bilaterales. Aorta torácica y arteria pulmonar de calibre conservado. Placas de calcio en la pared aórtica y arterias coronarias. Corazón de tamaño normal. No se observan adenopatías hiliares o mediastínicas. Linfonodos cervicales inferiores y axilares normales. No se observan lesiones óseas traumáticas destructivas. Planos musculares y adiposos de aspecto tomográfico conservado. No se observan procesos expansivos o colecciones.
Impresión: Bandas atelectásicas subsegmentarias basales bilaterales. Aterosclerosis aórtica y coronaria.